Informe de TC de tórax
Hallazgos: Árbol tráqueo bronquial principal permeable. Pulmones hipoinsuflados, sin imágenes de condensación, ni nódulos pulmonares sospechosos. Enfisema centrolobulillar y para septal. Atelectasias subsegmentarias en la língula y en segmentos basales de ambos lóbulos inferiores. No se observa derrame pleural. Corazón de tamaño normal. Grandes vasos mediastínicos de calibre y trayecto conservado. Ateromatosis aórtica. No se identifican linfonodos mediastínicos aumentados de tamaño. Incurvación escoliótica decúbito de convexidad derecha asociada acentuada cifosis. Cambios degenerativos multisegmentarios. Imágenes hipodensas en ambos lóbulos tiroideos, sugerentes de nódulos, el mayor a izquierda, de 30 mm. Acentuada osteopenia.
Impresión: Enfisema pulmonar. Ateromatosis aórtica. Nodulos tiroideos